Tomografía computada de tórax

Antecedentes:
Sarcoma de antebrazo izquierdo. Etapificación.

Descripción de hallazgos:
Vía aérea permeable. Bronquiectasia aislada en el segmento basal lateral izquierdo. Opacidades lineales y leve vidrio esmerilado bibasal. No se observan nódulos pulmonares sospechosos. Pequeño foco de ocupación del espacio aéreo periférico en el segmento apicoposterior izquierdo inespecífico, posiblemente de origen inflamatorio. No se observa derrame pleural. Aorta de trayecto y calibre conservado. Placas de calcio en la pared aórtica y en arterias coronarias. Arteria pulmonar de calibre conservado. Corazón con prominencia de las cavidades izquierdas. Algunas calcificaciones en la válvula aórtica. Linfonodos mediastínicos e hiliares de tamaño normal. Esófago de grosor conservado. Pequeña hernia hiatal. Linfonodos cervicales inferiores y axilares normales. Estructura ósea sin lesiones destructivas o infiltrativas. Artropatía gleno-humeral bilateral.

Impresión:
Examen sin evidencia de diseminación torácica. Pequeño foco de relleno alveolar superior izquierdo inespecífico. Bronquiectasia aislada en el lóbulo inferior izquierdo.